Tomografía computada de tórax

Descripción de hallazgos:
Se logra adecuado contraste a nivel de arteria pulmonar y sus ramas segmentarias. Multiples defectos de llene endoluminales compatibles con trombos, localizados en origen de ambas arterias pulmonares y ramas segmentarias bilaterales. Arteria pulmonar de calibre normal, mide hasta 24 mm de diámetro máximo. La relación ventrículo derecho - ventrículo izquierdo es mayor a 1. Aorta toráxica, troncos arteriales supra aorticos y arteria pulmonar de calibre normales y permeables. Corazón de tamaño normal, sin derrame pericardico. Árbol tráqueo-bronquial principal de calibre normal y permeable. En el vértice pulmonar izquierdo, se identifica cavitación redondeada, bien delimitada, de pared gruesa, de aproximadamente 4,7 x 6,2 cm, con algunos tabiques en su interior. Opacidades en vidrio esmerilado bilaterales. No hay derrame pleural ni neumotórax. No se observa linfonodos mediastínicos mayores a 10 mm.

Impresión diagnóstica:
Tromboembolismo pulmonar de ambas arterias pulmonares y ramas segmentarias bilaterales, con signos de sobrecarga ventricular. Lesion cavitada pulmonar izquierda. Correlacionar con antecedentes clínicos.